TC de tórax
Hallazgos: Árbol tráqueo-bronquial principal permeable. Pulmones bien insuflados. Persisten bronquiectasias bilaterales cilindricas, con impactación mucosa en lóbulo medio, língula y lóbulo inferior izquierdo asociado a opacidades en el parenquima adyacente, sin cambios respecto a examen previo. Los focos de condensación en língula y segmento posterior del LII, han disminuido de tamaño. Han aparecido nuevos focos de condensación en el aspecto basal del lóbulo inferior derecho asociado a imágenes en árbol en brote. En el segmento superior y basal posterior del lóbulo inferior derecho se observan imágenes en arbol en brote no visibles en exámenes previos. No se observa derrame pleural. No se observa linfonodos mediastínicos aumentados de tamaño. Grandes vasos mediastínicos de trayecto y calibre normal. Corazón de tamaño normal.
Impresión: Bronquiectasias bilaterales asociado a impactación mucosa de la vía aérea. Remisión de los focos de condensación pulmonar de la língula y el LII. Aparición de nuevos focos de condensacion y de bronquiolitis en lóbulos superior e inferior derechos.